Tomografía computada de tórax

Hallazgos:
Vía aérea principal permeable. Pequeño traqueocele póstero-lateral derecho. No se observan focos de condensación. Atelectasias subsegmentarias en los lóbulos inferiores. Aorta torácica de calibre conservado, con placas de ateroma calcificadas en la región sinusal, arco y aorta descendente, así como en origen de arteria subclavia izquierda. Tronco de la arteria pulmonar de calibre normal. Corazón de tamaño conservado, con extensas calcificaciones coronarias. Linfonodos mediastínicos de tamaño normal, algunos de ellos calcificados.

Impresión:
Ateromatosis cálcica aórtica según lo descrito, de tronco supraaórticos y extensa en arterias coronarias.